Descripción de hallazgos:
Tráquea y bronquios principales permeables. Pulmones poco insuflados, con opacidades hipo ventilatorias basales bilaterales que se resuelven en prono. No se demostró masas o nódulos pulmonares sospechosos. Corazón y vasos mediastínicos de calibre y configuración normal. No se demostró adenopatías. En el esqueleto torácico no observo lesiones destructivas.

Impresión diagnóstica:
Sin hallazgos de significado patológico específico.